Tomografía computada de tórax
Hallazgos: Árbol tráqueo-bronquial principal permeable. No se ve solución de continuidad de su pared. Grandes vasos mediastínicos de trayecto y calibre normal. Se observa presencia de gas que rodea las estructuras mediastínicas y diseca planos musculares cervicales anteriores, vasos mediastínicos y cervicales, hasta hiato diafragmático y estructuras bronquiales más proximales al hilio, mayor a izquierda. No se observa neumotórax. Pulmones bien insuflados, sin imágenes de condensación ni nódulos. No se observa derrame pleural. No se observa linfonodos mediastínicos aumentados de tamaño. Corazón de tamaño normal.
Impresión: Neumomediastino extenso, que no provoca colapso de estructuras vasculares ni bronquiales, con extensión cervical y enfisema insterticial peribronquial, esto ultimo sugiere origen en rotura alveolar.